Hallazgos:
Arbol tráqueo bronquial principal permeable. Escasas imágenes de enfisema paraseptal y centro acinar. Tenues densidades centro-lobulillares en ambos pulmones particularmente los lóbulos superiores, compatibles con bronquitis respiratoria asocia a hábito tabáquico. No se observa nódulos pulmonares sospechosos. Estructuras vasculares mediastínicas de trayecto y calibre normales. Calcificaciones parietales aórticas. Calcificaciones en territorio de arterias coronarias. Cámaras de tamaño normal. Adenopatías retrocrurales. Adenopatía infraclavicular izquierda y axilar derecha.

Impresión diagnóstica:
Adenopatías retrocrurales, infraclavicular izquierda y axilar derecha